Hallazgos: Tráquea y bronquios principales permeables de calibre conservado. No se observan focos de condensación. Nódulo de 2 mm en el segmento lateral del lóbulo medio, sin cambios respecto a examen previo. Nódulo de 4 mm en el segmento basal anteromedial del LII. Densidad reticular intralobulillar, a nivel subpleural posterior del pulmón derecho, que puede estar en el contexto de hipoinsuflación. Áreas parcheadas de engrosamiento pleural en forma bilateral, de hasta 10 mm de espesor, presente en examen previo, algunas con calcificaciones, que no realzan con la administración del contraste. No se observa derrame pleural. Grandes vasos mediastínicos de calibre conservado. La arteria pulmonar mide 26 mm, la aorta ascendente 31 mm y la descendente 24 mm. Calcificaciones parietales aórticas y de arterias coronarias. Corazón de tamaño normal. Pericardio sin alteraciones. No se observa linfonodos mediastínicos, hiliares, ni parietales aumentados de tamaño. Estructura ósea sin alteraciones.
Impresión: Examen sin variaciones respecto a tomografía de octubre del año 2012.